Informe de TC de tórax
Descripción de hallazgos: Corazón y cámaras cardíacas de tamaño normal. Relación VD/VI menor a 1. El tronco de la arteria pulmonar mide 26 mm de diámetro. La aorta ascendente mide 37 mm y la descendente 27 mm de diámetro a este mismo nivel. No se observan defectos de llenado de la arteria pulmonar principal, sus ramas lobares, segmentarias o subsegmentarias. Se observan algunos linfonodos mediastínicos levemente aumentados de tamaño de hasta 19 mm en ubicación pretraqueal y en la ventana aorto-pulmonar. Aorta, vena cava superior, rama supraaórticas permeables, algunas placas ateromatosas parcialmente calcificadas en aorta descendente, sin estenosis significativa. Tráquea y vía aérea principal permeable, de calibre conservado. Se observa moderado enfisema centrolobulillar y paraseptal predominantemente en lóbulos superiores. Se identifican opacidades reticulares mezcladas con áreas de relleno alveolar de predominio periférico y patron perilobulillar en ambos lóbulos inferiores, sobre todo hacia posterior, subsegmentarias. Nódulos pulmonares completamente calcificados de 2 mm en segmento apical del lóbulo superior derecho (2) y segmento anterior del lóbulo superior derecho. Nódulo pulmonar completamente calcificado de 3 mm en el segmento lingular inferior. Nódulo completamente calcificado de 4 mm en el segmento superior del lóbulo inferior izquierdo. Nódulo completamente calcificado de 4 mm en el segmento lingular superior. No se observa derrame pleural o neumotórax. Nódulo pulmonar de 3 mm subpleural en el segmento lateral del lóbulo medio, sin variaciones.
Impresión: No se ve signos de extensión intratoracica de su enfermedad de base. En relación a estudio previo han aparecido signos de neumonia organizada bibasal (OP), lo que puede corresponder a manifestación de daño pulmonar por drogas. Enfisema pulmonar moderado.